Tomografía computada de tórax

Descripción de hallazgos:
Tubo endotraqueal con extremo distal a 3 cms de la carina. Catéter venoso central subclavio derecho con extremo distal en vena cava superior. Cateter venoso central yugular izquierdo, con extremo distal en tronco venoso braquiocefalico. Árbol traqueo-bronquial principal permeable. Pulmones insuflados, con focos de condensación bibasales, sin cambios significativos respecto a examen previo. Enfisema centrilobulillar de predominio en lóbulos inferiores y mayor a derecha. Moderado derrame pleural bilateral, sin cambios respecto a examen previo. Corazón de tamaño normal. No se identifica derrame pericárdico. Grandes vasos mediastínicos de trayecto y calibre normales. Ateromatosis aórtica. No se observan linfonodos mediastínicos aumentados de tamaño. Nódulos tiroideo derechos, sin cambios.

Impresión:
Focos de condensación bibasales y moderado derrame pleural bilateral, sin cambios significativos respecto a examen previo.